TC de tórax
Hallazgos: Árbol tráqueo-bronquial principal permeable. Grandes vasos mediastínicos de trayecto y calibre normal. Pulmones bien insuflados, sin nódulos. Finas bandas pleurales en ambos ápices y atelectasicas bibasales. No se observa derrame pleural. Lesion ovalada de 19 mm. paraaortica izquierda adyacente a D11, homogenea y con escaso realce tras el contraste. Corazón de tamaño normal.
Impresión: Adenopatia paraaortica izquierda baja.